INFORME DE TC DE TÓRAX
HALLAZGOS: Árbol traqueobronquial principal permeable. Grandes vasos mediastínicos de trayecto y calibre normal. Adenopatías aortopulmonares de 11 mm de diámetro. Los restantes linfonodos mediastínicos se observan de tamaño dentro de rangos normales, Nódulo sólido de 10 mm en el segmento medial del lóbulo medio, contactando la pleura mediastinica. Nódulo de 7 mm en el segmento superior del lóbulo inferior derecho, contactando la cisura mayor. Nódulo sólido subpleural de 13 mm en el segmento basal posterior del lóbulo inferior derecho. Nódulo de 10 mm de diámetro en el segmento apical del lobulo superior derecho, contactando la pleura mediastínica. Nódulo de 4 mm en el segmento anterior del lobulo superior izquierdo. Banda lineal en el lóbulo inferior izquierdo . No se observa derrame pleural. Corazón de tamaño normal.
IMPRESIÓN: Nódulos pulmonares bilaterales, compatibles con metástasis. Adenopatía mediastínica aortopulmonar.